Hallazgos:
Vía aérea principal permeable, secreciones en el lumen de la tráquea. No se observa focos de condensación, vidrio esmerilado ni nódulos pulmonares de carácter sospechoso. Enfisema pulmonar paraseptal y centrolobulillar leve bilateral. Algunas densidades nodulares pequeñas periféricas en vidrio esmerilado en los lóbulos superiores, posiblemente bronquiolitis respiratoria en relación con hábito tabáquico. No se identifica derrame pleural ni neumotórax. Grandes vasos mediastínicos de calibre conservado. Placas de ateroma parcialmente calcificadas parietales aórticas. Corazón de tamaño normal. No se observa derrame pericárdico. Calcificaciones en arterias coronarias. No se observan adenopatías ni lesiones óseas de carácter agresivo. Muy pequeños nódulos tiroideos hipodensos. Pequeñas imágenes focales hepáticas hipodensas, posiblemente quistes.

Impresión:
Sin evidencias de neumonía. Ateromatosis aortocoronaria. Enfisema pulmonar. Pequeños nódulos tiroideos.